INFORME DE TC DE TÓRAX
DESCRIPCIÓN DE HALLAZGOS: Traquea y bronquios principales permeables y de calibre normal. Adyacente a la cisura mayor derecha se visualiza un pequeño nódulo de 2 mm. No se observan focos de condensación ni signos de enfermedad intersticial. Superficies pleurales normales. Grandes vasos de configuración y calibre conservado. Corazón de tamaño normal. No se observan linfonodos hiliares o mediastínicos aumentados de tamaño. Glándula suprarrenal izquierda normal. En la séptima vértebra dorsal se observa una pequeña imagen cistoidea de 5 mm, de aspecto no agresivo.
IMPRESIÓN: Pequeño nódulo pulmonar derecho de naturaleza indeterminada. Pequeña imagen cistoidea vertebral inespecífica.